Tomografía computada de tórax

Hallazgos:
Tumor de urotelio izquierdo, trombo en vena renal y vena cava. Etapificación. Hallazgos. Adecuado contraste de la arteria pulmonar. Defectos de llene y dilatación de ramas segmentarias apical del lóbulo superior derecho, medial y lateral del lóbulo medio y en rama basal posterior del lóbulo inferior derecho compatibles con trombos. Tronco arterial pulmonar de calibre normal. Corazón con leve dilatación de la aurícula izquierda, calcificación del anillo mitral. No se observa derrame pericárdico. Aorta de calibre normal, con placas de ateroma parietales. Derrame pleural bilateral moderado, sin signos de organización. Algunos linfonodos mediastínicos menores de 10 mm. Vía aérea principal permeable. No se observa condensaciones ni nódulos de carácter sospechoso. Atelectasia parcial de los lóbulos inferiores. Pequeña calcificación mamaria izquierda.

Impresión:
Tromboembolismo pulmonar agudo segmentario derecho, sin signos de sobrecarga ventricular derecha. Moderado derrame pleural bilateral. Cardiomegalia leve. Ateromatosis aórtica.